Tomografía computada de tórax
Hallazgos: Árbol tráqueo-bronquial principal permeable. Grandes vasos mediastínicos de trayecto y calibre normal. Pulmones bien insuflados, sin imágenes de condensación. Bronquiectasias aisladas en el segmento lateral del lóbulo medio. En ambas bases se observan pequeñas opacidades nodulares de aspecto benigno. No se observa derrame pleural. No se observa linfonodos mediastínicos aumentados de tamaño. Corazón de tamaño normal.
Impresión: Bronquiectasias en el lóbulo medio.